TOMOGRAFÍA COMPUTADA DE TÓRAX

HALLAZGOS:
Vía aérea central permeable. Secreciones en la traquea. No se observan focos de condensación en el parénquima pulmonar. Ascenso del diafragma u bandas atelectásicas basales bilaterales. No se observan nódulos mayores de 3 mm. No se observa derrame pleural ni alteraciones en las superficies pleurales. Corazón de tamaño normal. Grandes vasos mediastínicos de trayecto normales, el tronco de la arteria pulmonar es parcialmente evaluable., impresiona aumentada de calibre (33 mm). Leve ateromatosis aórtica y de arterias coronarias. No se observa derrame pericárdico. No se observan linfonodos mediastínicos aumentados de tamaño.

IMPRESIÓN:
Atelectasias basales bilaterales. Dilatación de arteria pulmonar. Ateromatosis aórtica.